TC DE TÓRAX
HALLAZGOS: Árbol traqueo-bronquial principal permeable. Pulmones adecuadamente insuflados, sin imágenes de condensación ni nódulos. Superficies pleurales y pericardio sin alteraciones. Corazón de tamaño normal. Leve ateromatosis coronaria calcificada. Grandes vasos mediastínicos de trayecto y calibre normales. Como variante anatómica se identifica la arteria vertebral izquierda hipoplasica. No se observa linfonodos mediastínicos aumentados de tamaño. Esqueleto torácico sin lesiones traumáticas ni infiltrativas evidentes. Pequeñas hernias diafragmáticas posteriores con contenido adiposo.
IMPRESIÓN: Leve ateromatosis coronaria.